Hallazgos:
Adecuado contraste de la arteria pulmonar y sus ramas principales. Dilatación y defectos de llene en rama subsegmentaria basal posterior del lóbulo inferior derecho y en ramas para los segmentos basales posterior y lateral del lóbulo inferior izquierdo, compatibles con trombos. Tronco arterial pulmonar de calibre normal. Cámaras cardíacas de tamaño normal, sin derrame pericárdico. Aorta torácica permeable y de calibre conservado. No se observa adenopatías mediastínicas. Reservorio de quimioterapia en región pectoral derecha con catéter con extremo distal insinuado en aurícula derecha. Leve derrame pleural izquierdo, algo menor que en examen previo. Se ha retirado el tubo de drenaje pleural izquierdo. Enfisema de partes blandas en pared torácica izquierda. Vía aérea principal permeable, con algunas secreciones en la tráquea. Foco de relleno alveolar periférico triangular de base pleural en el segmento basal posterior del lóbulo inferior derecho. Atelectasias en banda en lóbulo superior izquierdo y atelectasia basal posterior izquierda. Leve neumotórax izquierdo, similar a examen previo. Lesiones del esqueleto torácico y nódulos pulmonares bilaterales descritos previamente, sin cambios

Impresión:
Tromboembolismo pulmonar segmentario izquierdo y subsegmentario derecho de aspecto agudo, sin signos de sobrecarga ventricular derecha. Pequeño foco de condensación basal posterior derecho, sugerente de infarto - hemorragia pulmonar. Resto del examen sin cambios significativos.